Hallazgos: Árbol traqueo-bronquial principal permeable. Pulmones adecuadamente insuflados, sin imágenes de condensación. Nódulo bien demlimitado, en vidrio esmerilado, de 8 mm en el segmento apical del lóbulo superior derecho. Banda atelectásica basal izquierda. Superficies pleurales y pericardio sin alteraciones. Corazón de tamaño normal. Grandes vasos mediastínicos de trayecto y calibre normales. Aisladas placas de ateroma calcificadas en el cayado aórtico. Aumento de tamaño y número de linfonodos paratraqueales superiores y paratraqueales inferiores, junto a un linfonodo subaórtico de 13 mm en su eje mayor. Esqueleto torácico sin lesiones traumáticas ni destructivas evidentes.
Impresión: Nódulo pulmonar derecho de aspecto indeterminado. Algunos linfonodos mediastínicos aumentados de tamaño, según lo descrito.